TOMOGRAFÍA COMPUTADA DE TÓRAX
DESCRIPCIÓN DE HALLAZGOS: Vía aérea principal permeable. Enfisema paraseptal sustancial y centroacinar leve. Algunas bandas parenquimatosas, de discreto mayor tamaño en el segmento superior del LID. El compromiso pulmonar intersticial fibrosante no presenta cambios en sus características y extensión. Se estima una extensión entre 20-30%. En el lobulo superior derecho se ha hecho evidente una opacidad periférica de aproximadamente 23 mm ocupando una zona preexistente de enfisema y fibrosis No se observan nódulos sospechosos. No se identifica derrame pleural. Corazón de tamaño normal. No se aprecia derrame pericárdico. El tronco de la arteria pulmonar mide 32 mm. Resto de grandes vasos mediastínicos de calibre normal. Adenopatías axilares bilaterales de hasta 13 mm e hiliar izquierda de 11 mm. No se observa lesiones óseas traumáticas ni destructivas. Hemangioma en cuerpo vertebral de T10. Nódulos tiroideos bilaterales de hasta 8 mm. Hernia hiatal. Cambios postquirúrgicos de manga gástrica. Clips quirúrgicos en lecho vesicular. Nódulo suprarrenal izquierdo de 10 mm y -5 UH.
IMPRESIÓN DIAGNÓSTICA: Enfermedad pulmonar intersticial difusa fibrosante, compatible con NSIP fibrosa ya conocida (extensión 20-30%), sin evidencia de progresión. Leve enfisema pulmonar. Aparición de densidad periférica en el LSD de naturaleza indeterminada que se sugiere controlar. Adenopatías axilares bilaterales e hiliar izquierda. Resto del estudio sin cambios significativos.